Hallazgos:
Tráquea permeable, con tubo endotraqueal a aproximadamente 44 mm de la carina. Condensación y atelectasia completa de los lóbulos inferiores y parte de los lóbulos superiores. Foco de relleno alveolar peribroncovascular en el segmento anterior del lóbulo superior derecho. Enfisema pulmonar centrolobulillar y paraseptal bilateral. Opacidad irregular apical izquierda, inespecífica. Nódulo pulmonar de 3 mm en segmento medial del lóbulo medio. No se observa neumotórax. Moderado derrame pleural bilateral, mayor a derecha, de mayor cuantía que en estudio previo. El tronco de la arteria pulmonar mide aproximadamente 31 mm. Aorta torácica permeable y de calibre conservado, con algunas placas de ateroma parcialmente calcificadas y otras de superficie irregular en la aorta descendente. Corazón levemente aumentado de tamaño. Calcificaciones en arterias coronarias. Linfonodo paracardíaco derecho de 6 mm. Catéter venoso subclavio derecho con extremo en vena braquiocefálica izquierda y catéter venoso izquierdo con extremo en vena cava superior. Sonda enteral con extremo infradiafragmático.

Impresión:
Condensación y atelectasia de los lóbulos inferiores y parte de los lóbulos superiores. Moderado derrame pleural bilateral mayor a derecha, de mayor cuantía que en estudio previo. Enfisema pulmonar. Ateromatosis cálcica aórtica y coronaria, con placas de superficie irregular en aorta descendente.